DESCRIPCIÓN DE HALLAZGOS: Tráquea y bronquios principales permeables. Pulmones adecuadamente insuflados. No se observan imágenes de condensación pulmonar ni nódulos mayores de 5 mm. Superficie pleural y pericardio sin alteración. Corazón de tamaño normal. Grandes vasos mediastínicos de trayecto y calibre normales. No se identifican linfonodos mediastínicos ni hiliares mayores de 10 mm. Espondilosis dorsal.
IMPRESIÓN: Examen sin hallazgos de significado patológico.